Informe de TC de tórax
Descripción de hallazgos: Los pequeños nódulos pulmonares no presentan variaciones al comparar con estudio previo. El nódulo de mayor tamaño que se observaba en el segmento posterior del lóbulo inferior derecho ya no se observa. Enfisema pulmonar y bronquiectasias sin cambios. No se observa derrame pleural.. Grandes vasos del mediastino y corazón sin variaciones. Las adenopatías supraclaviculares y paraaórtica derecha descritas en estudio previo son de muy pequeño tamaño y no presentan cambios al comparar con estudio anterior. No se observan lesiones óseas destructivas. Catéter venoso con extremo en tronco braquiocefálico izquierdo. No se observan signos de trombosis.
Impresión: Regresión del nódulo pulmonar dominante basal derecho. Resto de los nódulos sin cambios. Linfonodos mediastínicos y supraclaviculares sin variaciones.